Tomografía computada de tórax
Hallazgos: Árbol tráqueo-bronquial principal permeable. Grandes vasos mediastínicos de trayecto y calibre normal. Pulmones bien insuflados. Nódulos de 3 mm en segmento lingular inferior. Banda atelectásica en segmento apical del lóbulo superior derecho. No se observa derrame pleural. No se observa linfonodos mediastínicos aumentados de tamaño. Corazón de tamaño normal. Imagen nodular de 24 x 22 mm en región mamaria derecha.
Impresión: Nódulo pulmonar izquierdo de naturaleza indeterminada. Nódulo mamario derecho.